Tomografía computada de tórax

Hallazgos:
Tráquea y bronquios fuentes permeables, con algunas secreciones en el lumen de la tráquea. Engrosamiento de la pared de la traquea. Obstrucción parcial de los bronquios segmentarios de los lóbulos inferiores posiblemente también por secreciones. Extenso derrame pleural bilateral y simétrico, de leve mayor cuantía que en examen previo. No se observa neumotórax. Condensación y atelectasia de los lóbulos inferiores asociado al derrame. Placas de ateroma parietales aórticas calcificadas, con elongación de los troncos supraaórticos. Tronco de la arteria pulmonar de calibre normal. Corazón de tamaño conservado. Calcificaciones en arterias coronarias. Leve derrame pericárdico. Linfonodos mediastínicos de tamaño normal. Catéter venoso yugular derecho con extremo en vena cava superior. Sonda enteral con extremo infradiafragmático. Nódulo hipodenso tiroideo derecho de aproximadamente 20 mm. Moderada cantidad de líquido libre abdominal. Hernia hiatal con contenido adiposo y líquido en su interior.

Impresión:
Extenso derrame pleural bilateral y leve derrame pericárdico. Condensación y atelectasia de los lóbulos inferiores asociado al derrame. Ateromatosis cálcica aórtica y de arterias coronarias. Hernia hiatal.